TOMOGRAFÍA COMPUTADA DE TÓRAX

HALLAZGOS:
Vía aérea principal permeable. Bronquiectasias cilíndricas en el segmento basal posterior del lóbulo inferior derecho. Atelectasias subsegmentarias en los segmentos basales lateral y posterior del lóbulo inferior izquierdo, en el segmento apicoposterior del lóbulo superior izquierdo y en los segmentos basales posterior y medial del lóbulo inferior derecho. No se observa focos de condensación ni nódulos sospechosos. Superficies pleurales sin alteraciones. Aurícula izquierda aumentada de tamaño, calcificación del anillo mitral. Pericardio sin alteraciones. Placas de ateroma parcialmente calcificadas en aorta y coronarias. Grandes vasos mediastínicos de trayecto normal. Tronco de la arteria pulmonar aumentado de diámetro, mide 40 mm. No se observa linfonodos mediastínicos, hiliares ni axilares aumentados de tamaño. Nódulo tiroideo hipodenso izquierdo. Esqueleto torácico sin lesiones infiltrativas ni traumáticas. Aumento de tamaño y heterogeneidad del tejido mamario izquierdo con engrosamiento del plano dermo-epidérmico adyacente concordante con el diagnóstico de referencia.

IMPRESIÓN DIAGNÓSTICA:
Examen sin hallazgos de diseminación intratorácica de su primario conocido. Bronquiectasias cilíndricas derechas. Signos de hipertensión pulmonar. Aumento de tamaño de la aurícula izquierda. Nódulo tiroideo izquierdo. Ateromatosis aórtica y coronaria.